Tomografía computada de tórax

Descripción de hallazgos:
Adecuado contraste de la arteria pulmonar y sus ramas. No se identifica defectos de llene sugerentes de trombos. Tronco de la arteria pulmonar de calibre normal, mide 22 mm. Aorta torácica permeable de calibre normal, con algunas placas de ateroma parcialmente calcificadas, especialmente en arco y aorta descendente. Corazón de tamaño normal. No se observa derrame pericárdico. No se observa adenopatías mediastínicas ni derrame pleural. Aumento de tamaño de la glándula tiroides, con nódulos bilaterales, algunos calcificados. Vía aérea principal permeable, leve engrosamiento parietal bronquial difuso. Enfisema pulmonar leve, de predominio paraseptal. Pequeños nódulos sólidos de 4 mm en el segmento apical del lóbulo superior derecho (imagen 75) y en el segmento superior del lóbulo inferior izquierdo (imagen 148) sin cambios. Se ha resuelto la opacidad en vidrio esmerilado descrita previamente en el lóbulo superior derecho. Tenues densidades micronodulares centrolobulillares periféricas en los lóbulos superiores, posiblemente bronquiolitis respiratoria en relación con hábito tabáquico. Esqueleto torácico sin lesiones infiltrativas. Acentuados cambios degenerativos en la columna vertebral. Pequeña hernia hiatal por deslizamiento. Disminución difusa de la densidad hepática, compatible con esteatosis. Lesión focal hepática hiperdensa de 16 mm en el segmento VIII, de naturaleza indeterminada, pudiera corresponder a hemangioma.

Impresión:
Sin evidencias de tromboembolismo pulmonar. Enfisema pulmonar. Resolución de la opacidad nodular en vidrio esmerilado. Pequeños nódulos pulmonares bilaterales de naturaleza indeterminada, sin cambios. Ateromatosis aórtica. Bocio nodular.